Tomografía computada de tórax
Descripción de hallazgos: Tráquea y bronquios principales permeables, con tubo endotraqueal bien posicionado a más de 3 cm de la carina. Los focos de condensación atelectásicos de ambos lóbulos inferiores no presentan cambios significativos respecto a examen previo. Se han agregado algunas áreas en vidrio esmerilado en ambos lóbulos superiores mayor a derecha. Moderado derrame pleural bilateral, con leve aumento de cuantía a derecha. Grandes vasos mediastínicos de trayecto y calibre habitual. Corazón de tamaño normal. Cambios post quirúrgicos a nivel del mediastino anterior con interposición de asa enteral sin grandes respecto a examen previo. La pequeña colección a nivel del mediastino superior izquierdo se observa de menor volumen que el examen previo. No se observan linfonodos mediastínicos mayores a 10 mm.
Impresión diagnóstica: Foco de condensación atelectásicos bibasales sin cambios respecto a examen previo. Leve aumento del derrame pleural a derecha, sin cambios del derrame a izquierda. Pequeños focos de vidrio esmerilado en ambos lóbulos superiores, no evidentes en estudio previo. Cambios post quirúrgicos a nivel del mediastino superior izquierdo, con pequeña colección de menor volumen que el examen previo.